Informe de TC de tórax
Hallazgos: Arbol traqueo bronquial de calibre conservado, permeable. Vasos supraaórticos y mediastínicos de calibre normal, permeables. No identifico linfonodos mediastínicos aumentados de tamaño. Campos pulmonares se observan bien expandidos presentando condensaciones de aspecto atelectásico bilaterales y leve derrame pleural asociado. No identifico imágenes sugerentes de nódulos en el espesor del parénquima. No observo signos de neumotórax. Catéter venoso central en vena cava superior ingresando por vena subclavía del mismo lado.
Impresión: Condensaciones bibasales de aspecto atelectásico asociado a derrame pleural bilateral en leve cuantía.